TC de tórax

Hallazgos:
Vía aérea principal permeable, con algunas secreciones en el lumen de la tráquea. No se observan focos de condensación ni nódulos pulmonares mayores de 4mm. No se observa derrame pleural. Superficies pleurales lisas. Grandes vasos del mediastino permeables, de calibre normal. Corazón de tamaño normal. Linfonodos prevascular de 9 mm y paracardiaco derecho de 7 mm, inespecíficos. Esqueleto torácico sin lesiones destructivas.

Impresión:
Examen sin evidencias de diseminación torácica de enfermedad de base.